Tomografía computada de tórax
Hallazgos: Árbol traqueo-bronquial principal permeable. Han disminuido las opacidades en vidrio esmerilado y los focos de condensación bilaterales parcheados de predominio periférico y en ambas bases. Persisten algunos de los focos de condensación, más evidentes en lóbulo medio, língula y segmentos basales bilaterales de ambos lóbulos inferiores. Leve engrosamiento septal liso bilateral. Bronquiolectasias aisladas en los lóbulos superiores. Derrame pleural laminar izquierdo. Corazón de tamaño normal. Pericardio sin alteraciones. No se observan linfonodos mediastínicos mayores de 10 mm. Pequeñas adenopatías hiliares bilaterales de hasta 8 mm. Disminución de tamaño de las adenopatías axilares. Pequeños nódulos hipodensos tiroideos a derecha. Esqueleto torácico sin lesiones. Catéter central derecho con extremo distal en vena cava superior.
Impresión: Disminución del compromiso alveolar bilateral. Pequeñas adenopatías hiliares. Derrame pleural laminar izquierdo. Nódulos tiroideos.